INFORME DE TC DE TÓRAX

ANTECEDENTES CLÍNICOS:
Sepsis de foco pulmonar. HD. Fibrilación auricular.

DESCRIPCIÓN DE HALLAZGOS:
Traquea y bronquios permeables, de calibre conservado. Extensas opacidades en vidrio esmerilado en el LS e inferior derecho, y focos de condensación en LM y segmento superior del lóbulo inferior izquierdo. No se observan nódulos pulmonares. Leve derrame pleural derecho, marginal. Grandes vasos del mediastino de trayecto y calibre conservado. Calcificaciones parietales aórticas y de arterias coronarias. Corazón aumentado de tamaño. No se observan adenopatías hiliares o mediastínicas. No se identifican lesiones óseas.

IMPRESIÓN DIAGNÓSTICA:
Extensos focos de vidrio esmerilado del pulmón derecho y condensación en LM y LII, compatibles con neumonía. Derrame pleural marginal derecho. Aterosclerosis aórtica y coronaria.